INFORME DE TC DE TÓRAX

HALLAZGOS:
Árbol tráqueo-bronquial principal de calibre normal y permeable. Conglomerado de adenopatias mediastínicas que determinan una masa, que envuelve y desvía la traquea a derecha y compromete bronquios fuente y grandes vasos mediastínicos Multiples linfonodos cervicales y axilares aumentados de tamaño. Pulmones bien insuflados, Pequeñas opacidades en vidrio esmerilado en segmento apico posterior del LSI No se identifican nódulos mayores a 5 mm. No hay derrame pleural ni neumotórax. Aorta toráxica, troncos arteriales supra aorticos y arteria pulmonar de calibre normales. Corazón de tamaño normal, sin derrame pericardico.

IMPRESIÓN:
Masa mediastínica que contacta traquea, bronquios fuente y vasos mediastinos sugerente de linfoma.